INFORME DE TC DE TÓRAX

DESCRIPCIÓN DE HALLAZGOS:
Examen técnicamente adecuado, con buena opacificación de la arteria pulmonar y sus ramas. No se observan defectos de llene en el árbol arterial pulmonar compatibles con trombos. Tronco de la arteria pulmonar de 26 mm de diámetro. Cámaras cardiacas de tamaño conservado, con relación VD/VI < 1. Stent coronario en la arteria DA Grandes vasos mediastínicos sin alteraciones. No se observan linfonodos mediastínicos aumentados de tamaño. No se observa derrame pleural ni pericárdico. Árbol traqueo-bronquial principal permeable. Pulmones adecuadamente insuflados, sin imágenes de condensación ni nódulos mayores a 6 mm. Esqueleto torácico con cambios degenerativos. Reservorio de quimioterapia sobre el pectoral derecho, con extremo distal en vena braquiocefálica derecha. Pequeña hernia hiatal. Estómago distendido, con abundante contenido alimentario, el cual es espontáneamente hiperdenso en algunas áreas, lo cual podría corresponder a medicamentos (comprimidos) en disolución.

IMPRESIÓN:
Examen negativo para TEP.